Informe de TC de tórax

Antecedentes:
Accidente vascular por embolia paradojal. Búsqueda de trombos.

Descripción de hallazgos:
Se realizó estudio con contraste predominante en el territorio vascular pulmonar. No se observan defectos de llene que sugieran tromboembolismo. El tronco de la arteria pulmonar de calibre conservado. Corazón de tamaño normal. No se observan trombos en las cavidades izquierdas. Dilatación aneurismática del septo interauricular que se proyecta hacia la aurícula, de 13 mm. No observo evidente de comunicación en este estudio. Aorta de trayecto y calibre conservado, sin úlceras, placas de ateroma complicadas o trombos. El lumen de la aorta descendente distal no es evaluable. Troncos supraaórticos permeables. Vía aérea permeable. Parénquima sin focos de condensación ni nódulos mayores de 5 mm. No se observa derrame pleural. Linfonodos hiliares y mediastínicos normales. Estructura ósea sin lesiones.

Impresión diagnóstica:
Sin hallazgos sugerentes de trombos. Aneurisma del septo interauricular.